TC de tórax

Descripción de hallazgos:
Estudio limitado por artefactos de movimiento y falta de inspiracion. Marcapaso en region toraxica superior izquierda, con electrodo en ventrículo derecho. Árbol tráqueo-bronquial principal de calibre normal y permeable. Pulmones hipoinsuflados, sin condensación. Pequeño derrame pleural derecho. No hay neumotórax. Aorta toráxica elongada, troncos arteriales supra aorticos de calibre normales. Calcificaciones parietales aórticas. Arteria pulmonar dilatada, mide hasta 31 mm. Corazón aumentado de tamaño, sin derrame pericardico. Extensas calcificaciones coronarias. No se observa linfonodos mediastínicos mayores a 10 mm. En ventana ósea no se ven rasgos de fracturas.

Impresión:
Leve derrame pleural derecho. Ateromatosis calcica aortica y de arterias coronarias. Signos de hipertension pulmonar. Cardiomegalia.